TC DE TÓRAX
HALLAZGOS: Árbol traqueo-bronquial principal permeable. Pulmones adecuadamente insuflados. Opacidades en vidrio esmerilado de distribución periférica, que compromete casi todos los lóbulos pulmonares. Opacidad reticulares subpleurales bibasales. Atelectasias segmentarías en el lóbulo medio, língula y basal izquierda. Superficies pleurales y pericardio sin alteraciones. Corazón de tamaño normal. Calcificaciones del plano valvular aórtico y mitral. Dilatación aneurismática de la aorta ascendente, mide hasta 4,2 cm de diámetro en este estudio sin contraste. Restante segmentos aórticos y grandes vasos mediastínicos de calibre normales. Placas parietales calcificadas de la aorta, arco aórtico y de vasos supraaórticos. Linfonodo paratraqueal inferior derecho parcialmente calcificado. No se observan linfonodos mediastínicos mayores a 10 mm. Espondilosis dorsal. Esqueleto torácico sin lesiones traumáticas ni aspecto agresivo
IMPRESIÓN DIAGNÓSTICA: Compromiso parenquimatoso pulmonar bilateral multifocal compatible con proceso inflamatorio infeccioso en evolución con un patrón sugerente de neumopatía Covid19. Dilatación aneurismática de la aorta ascendente. Calcificación del plano valvular aórtico y mitral. Ateromatosis cálcica de la aorta y de vasos supraaórticos. Espondilosis dorsal.